Hallazgos:
Árbol traqueo bronquial principal permeable. No se observan focos de condensación ni nódulos pulmonares sospechosos. Superficies pleurales y pericardio sin alteraciones. Corazón de tamaño normal. Grandes vasos mediastínicos de calibre y trayecto conservado, permeable. Linfonodos mediastínicos de tamaño normal. Reservorio subcutáneo de quimioterapia en región pectoral izquierda con extremo distal en vena cava superior. Esqueleto torácico sin lesiones destructivas.

Impresión diagnóstica:
Examen sin evidencias de diseminación de enfermedad de base.